Informe de TC de tórax

Hallazgos:
Tráquea y bronquios principales permeables. No han aparecido nódulos pulmonares ni condensaciones. Persiste atelectasia subsegmentaria del lóbulo medio. Cisura accesoria del lóbulo inferior derecho. No se observa derrame pleural. Corazón de tamaño normal. Pericardio fino, con mínimo derrame. Grandes vasos mediastínicos de trayecto y calibre normal. Leve dilatación de arterias bronquiales hasta 3 mm. Adenopatías axilares izquierdas de hasta 17 mm en el eje mayor, no presentes en examen previo. Esqueleto torácico sin lesiones traumáticas ni destructivas. Reservorio de quimioterapia infraclavicular derecho con extremo de catéter en vena cava superior. Pequeña hernia hiatal por deslizamiento.

Impresión:
Adenopatías axilares izquierdas, inespecíficas. Pequeña hernia hiatal. Leve dilatación de arterias bronquiales.